Informe de TC de tórax
Hallazgos: Árbol traqueobronquial principal permeable. No se identifican focos de condensación. Nódulo sólido de 5 mm en el segmento posterior del LSD (imagen 68). Nódulo sólido de 5 mm subpleural ovalado en lóbulo superior izquierdo (imagen 54). Pequeñas imágenes de impactación mucosa bronquiolar. Finas bandas atelectásicas en los segmento basales del LII y la língula. No se observa derrame pleural ni neumotórax. Corazón de tamaño normal. No se observa derrame pericárdico. Grandes vasos mediastínicos de calibre normal. El tronco de la arteria pulmonar mide 23 mm. No se observan adenopatías mediastínicas. No se identifican lesiones óseas de aspecto agresivo.
Impresión diagnóstica: Nódulos pulmonares de naturaleza indeterminada.